Tomografía computada de tórax
Descripción de hallazgos: Tráquea y bronquios principales permeables, con discreta cantidad de secreciones traqueales y tubo traqueal situado a 14 mm de la carina. Persiste atelectasia casi completa del lóbulo inferior izquierdo y de gran parte del lóbulo inferior derecho. Se mantienen derrame pleural bilateral, con densidad de agua, ha aumentado levemente a derecha. No se observa neumotórax ni derrame pericárdico. No han aparecido focos de condensación ni nódulos sospechosos. Leve engrosamiento septal liso en los lóbulos superiores. Corazón de tamaño normal. Arteria pulmonar aumentada de calibre, mide 32 mm. El resto de los grandes vasos mediastínicos es de trayecto y calibre normales. Pequeñas adenopatías paracardíaca derecha, de 8 mm, en las cadenas mamarias internas de hasta 4 mm. No se identifica lesiones óseas destructivas. Sonda enteral con extremo distal intraabdominal. Catéter yugular derecho con extremo distal en vena cava superior.
Impresión diagnóstica: Tubo traqueal en posición baja. Atelectasia de lóbulos inferiores. Derrame pleural bilateral. Signos de edema pulmonar Dilatación del tronco de la arteria pulmonar. Pequeñas adenopatías mediastínicas y en cadenas mamarias.